Descripción de hallazgos: Tráquea y bronquios fuentes permeables. Múltiples nódulos pulmonares sólidos bilaterales de distintos tamaños y masa sólida pulmonar de aproximadamente 31 x 25 mm ubicada en la región central de los segmentos basales del lóbulo inferior derecho, comprometiendo las estructuras broncovasculares adyacentes y determinando algunos fenómenos atelectásicos hacia distal. Ocupación parcial del lumen de los bronquiolos distales del lóbulo inferior derecho. Derrame pleural laminar bilateral. Aorta torácica de calibre conservado, con algunas placas de ateroma parcialmente calcificadas y en troncos supraaórticos. El tronco de la arteria pulmonar mide 34 mm. Corazón de tamaño normal. Leve derrame pericárdico. No se observa linfonodos mediastínicos aumentados de tamaño.
Impresión diagnóstica: Masa pulmonar derecha y nódulos sólidos pulmonares bilaterales compatibles con implantes secundarios. Derrame pleural laminar bilateral. Leve derrame pericárdico. Aumento de calibre del tronco de la arteria pulmonar, hallazgo que puede traducir hipertensión pulmonar.